INFORME DE TC DE TÓRAX
HALLAZGOS: Tráquea y bronquios principales permeables. No se observa focos de condensación pulmonar. Tampoco nódulos pulmonares sospechosos. Pequeña atelectasia lingular inferior. Pleura y pericardio sin alteraciones. Corazón de tamaño normal. Grandes vasos mediastínicos de trayecto calibre normales. No se observa linfonodos mediastínicos e hiliares aumentados de tamaño. Esqueleto torácico sin evidencia de lesiones traumáticas ni de aspecto agresivo.
IMPRESIÓN DIAGNÓSTICA: Examen sin evidencia de diseminación intratorácica de primario conocido.